Informe de TC de tórax
Hallazgos: Examen limitado por artefacto de movimiento, con adecuada opacificación de la arteria pulmonar y sus ramas. No se observan defectos de llene en el árbol arterial pulmonar compatibles con trombos. Tronco de la arteria pulmonar de 20 mm de diámetro. Cámaras cardiacas de tamaño conservado, con relación VD/VI < 1. Grandes vasos mediastínicos permeables. Árbol traqueo-bronquial principal permeable. No se observa nódulos sospechosos. Quiste aéreo yuxtacisural derecho de 21 mm, de pared fina. Pequeña cantidad de líquido pleural cisural a derecha. Derrame pleural leve a izquierda, asociado a foco de condensación/atelectasia que compromete principalmente los segmentos basales lateral y anteromedial del lóbulo inferior. Atelectasia parcial del segmento apicoposterior de lóbulo superior izquierdo. No se observan linfonodos mediastínicos aumentados de tamaño. Esqueleto torácico sin lesiones traumáticas ni destructivas. Marcada escoliosis. Catéter central izquierdo con extremo distal insinuado vena cava superior.
Impresión: Examen sin evidencias de tromboembolismo pulmonar. Leve derrame pleural izquierdo, asociado a foco de condensación-atelectasia de esa base.